TOMOGRAFÍA COMPUTADA DE TÓRAX

HALLAZGOS:
Tráquea y bronquios principales permeables. Grandes vasos de calibre y trayectos normales. Escasas calcificaciones parietales aórticas. Pulmones adecuadamente insuflados. Persisten nódulos espiculados apical del lóbulo superior derecho, segmento apical del lóbulo inferior derecho y segmento basal laterales del lóbulo inferior derecho, singulares y ápico posterior del lóbulo inferior izquierdo, todos ellos sin variaciones significativas con respecto a estudio previo. Se han agregado áreas parchadas de vidrio esmerilado asociado a pequeñas opacidades redondeadas centro lobulillares en segmentos del lóbulo inferior derecho y tenuemente apical del lóbulo superior derecho. No se observa derrame pleural ni neumotórax. Corazón de tamaño conservado, sin derrame pericárdico. No se observan adenopatías mediastínicas mayores de 10mm. Hemangioma vertebral en el cuerpo vertebral de T12, sin variaciones con respecto a estudio previo. Mastectomía radical derecha.

IMPRESIÓN:
Múltiples nódulos pulmonares, sin variaciones significativas con respecto a estudio previo. Áreas en vidrio esmerilado descritas, posiblemente en contexto de enfermedad pulmonar inflamatoria ¿toxicidad a drogas? ¿infecciosa?